Informe de TC de tórax
Hallazgos: Pequeñas adenopatías en cadena mamaria interna izquierda de hasta 7mm, sin cambios. -------------------------------------------------Addendum final------------------------------------------------